INFORME DE TC DE TÓRAX

HALLAZGOS:
Tráquea y bronquios principales permeables. Secreciones traqueales. No se identifica condensaciones. Nódulo sólido de 5 mm en el segmento anterior del lóbulo superior derecho (imagen 84). Nódulo en vidrio esmerilado de aproximadamente 9 mm en el segmento basal lateral del lóbulo inferior derecho (imagen 196). Mínimo enfisema pulmonar paraseptal. Superficies pleurales y pericárdicas conservadas, sin derrame. Grandes vasos mediastínicos de calibre y trayecto conservado. Ateromatosis aórtica y coronaria izquierda. Linfonodos mediastínicos e hiliares de tamaño y aspecto normal. Pequeña hernia hiatal por deslizamiento. Cambios degenerativos en columna dorsolumbar. Nòdulo hipodenso renal izquierdo exofítico de 12 mm, de aspecto quístico.

IMPRESIÓN:
Nódulo en vidrio esmerilado del lóbulo inferior derecho, de naturaleza indeterminada. Se sugiere controlar en 6 a 12 meses. Pequeño nódulo sólido del lóbulo superior derecho, de naturaleza indeterminada. Ateromatosis aórtica y coronaria. Pequeña hernia hiatal. Mínimo enfisema pulmonar.